Tomografía computada de tórax

Descripción de hallazgos:
Arbol traqueobronquial principal permeable. Bronquio supernumerario para el segmento superior del lóbulo inferior derecho. Nódulo calcificado de 4 mm de diámetro en el segmento anterior del lóbulo superior derecho. Pequeñas densidades planas de aspecto benigno de 4 y 7 mm de diámetro en el lóbulo medio. Pequeño engrosamiento nodular en el plano de la cisura mayor a izquierda de 3 mm de diámetro. Finas bandas lineales hipoventilatorias en la base pulmonar izquierda. Cámaras cardiacas de tamaño normal. Las estructuras vasculares mediastínicas no presentan alteraciones. No se observan linfonodos mediastínicos aumentados de tamaño.

Impresión:
Nódulo calcificado de aspecto benigno y densidades planas también de aspecto benigno en los segmentos mencionados.